Informe de TC de tórax

Hallazgos:
Aterosclerosis del cayado aórtico y aorta descendente. Aorta ascendente de calibre conservado, mide 32 mm. Dilatación de aorta descendente desde el tercio medio con un diámetro máximo de 37 mm medido en el plano axial. No se observan signos de complicación. Troncos supraaórticos permeables y de calibre conservado. Vías venosas en vena cava superior. Corazón de tamaño normal. Calcificaciones en arterias coronarias. Tráquea y bronquios permeables. Tubo traqueal bien situado. Derrame pleural bilateral mayor a izquierda, sin signos de tabicación, de leve mayor cuantía que en el estudio previo. En el lado izquierdo tiene densidad de hasta 20 UH. lo que sugiere algún grado de contenido hemático del derrame. Atelectasia en los lóbulos inferiores adyacente al derrame. No se observan adenopatías hiliares o mediastínicas.

Impresión diagnóstica:
Aterosclerosis aórtica. Aneurisma de aorta descendente sin signos de complicación. Derrame pleural bilateral mayor a izquierda, de leve mayor cuantía. Atelectasia en los lóbulos inferiores asociado al derrame.